TC DE TÓRAX

DESCRIPCIÓN DE HALLAZGOS:
Árbol traqueobronquial principal permeable. Múltiples imágenes de relleno alveolar nodulares sólidas peribroncovasculares en todos los lóbulos pulmonares, de mayor tamaño en el segmento superior del lóbulo inferior izquierdo, periférica, de base pleural y con centro hipodenso. Atelectasia del segmento basal anterior del lóbulo inferior derecho y parcial del lóbulo superior izquierdo. Engrosamiento del intersticio axial bilateral y septal liso leve de predominio en lóbulos superiores. Superficies pleurales y pericardio sin alteraciones. Corazón de tamaño normal. Grandes vasos mediastínicos de trayecto y calibre normales. Linfonodos mediastínicos paraaórticos y cervicales inferiores izquierdos, prevasculares, subaórticos, subcarinales e hiliares bilaterales aumentados de tamaño hasta 13 mm en la región subcarinal, varios de centro hipodenso. Esqueleto torácico sin lesiones. Catéter yugular derecho con extremo distal en vena cava superior.

IMPRESIÓN:
Compromiso alveolar nodular multifocal, posiblemente de origen inflamatorio - infeccioso, con un foco de mayor tamaño en el lóbulo inferior izquierdo necrotizante. Considerar dentro de diagnósticos diferenciales, dado el contexto clínico, infección por hongos. Parece menos probable origen linfoproliferativo. Adenopatías hiliares y mediastínicas y compromiso intersticial pulmonar bilateral.